Informe de TC de tórax

Descripción de hallazgos:
Árbol tráqueo-bronquial principal permeable. En parénquima pulmonar su evaluación está algo limitada por presencia de artefacto de movimiento respiratorio, especialmente en las bases. En estas condiciones no identifico masas ni nódulos pulmonares, tampoco focos de condensación parenquimatosa. Discretos fenómenos hipoventilatorios en la porción dependiente de ambos campos pulmonares. La aorta presenta calcificaciones ateromatosas en el cayado, manteniendo un calibre normal. Corazón globalmente aumentado de tamaño. Arteria pulmonar de calibre normal. No observo derrame ni engrosamiento del pericardio. No observo derrame pleural. Hay fracturas costales múltiples consolidadas bilaterales. No observo adenopatías mediastínicas.

Impresión:
Sin evidencias de un foco de condensación pulmonar. Cardiomegalia. Fracturas costales múltiples bilaterales.